Hallazgos:
Aparentemente existe una lobectomía inferior derecha con clips quirúrgicos en el hilio de este mismo lado. Granulomas calcificados bilaterales. Pequeño nódulo de 3 mm. en el segmento superior del lóbulo inferior izquierdo, no calcificado. Leve derrame pleural izquierdo asociado a condensación subpleural sin engrosamientos nodulares visibles en este estudio. Grandes vasos de configuración y calibre normal. Corazón de tamaño normal. Linfonodos hiliares y mediastínicos sin alteración. Vía venosa en vena cava superior. Esófago con líquido, sin engrosamientos parietales. Fractura costal derecha antigua consolidada. Abundante ascitis. Litiasis vesicular.

Impresión:
Lobectomía inferior derecha. Pequeño nódulo de 3 mm., de aspecto indeterminado en el lóbulo inferior izquierdo. Leve derrame pleural izquierdo.